INFORME DE TC DE TÓRAX
HALLAZGOS: Árbol tráqueo-bronquial principal permeable. Grandes vasos mediastínicos de trayecto normal. El tronco de la arteria pulmonar mide 31 mm. Calcificaciones gruesas en cayado aórtico y en arterias coronarias. Pulmones bien insuflados, sin imágenes de condensación. Se observa nódulo sólido de 3 mm, de bordes definidos, en segmento posterior de LSD. Nódulo de 4 mm en el segmento lateral del lóbulo medio. Finas imágenes lineales basales de aspecto residual. No se observa derrame pleural. Se observa linfonodo pretraqueal con hilio graso de 12mm. Corazón de tamaño normal. Pericardio sin alteraciones.
IMPRESIÓN DIAGNÓSTICA: Pequeños nódulos sólidos derechos de naturaleza indeterminada.